Hallazgos:
Árbol traqueo-bronquial principal permeable. Pulmones adecuadamente insuflados, sin imágenes de condensación ni nódulos sospechosos. Densidad lineal de aspecto cicatricial en el LSD asociada a bronquiectasia aislada. Superficies pleurales y pericardio sin alteraciones. Corazón de tamaño normal. Grandes vasos mediastínicos de trayecto y calibre normales. El tronco de la arteria pulmonar de calibre normal ( mide 22 mm). Linfonodos en ambas regiones axilares, el mayor mide 13 mm de diámetro en su eje corto. No se observan linfonodos mediastínicos aumentados de tamaño. No se observan lesiones óseas agresivas.

Impresión diagnóstica:
Densidad lineal de aspecto cicatricial en el LSD. .